Informe de TC de tórax

Descripción de hallazgos:
Árbol traqueo-bronquial principal permeable. Pulmones adecuadamente insuflados, no se observa imágenes de condensación. Quiste aislado de 12 mm en LSD, sin cambios significativos. Nódulo solido de 3 mm en segmento anterior del LID (imagen 197), en estudio previo media 1 mm. Superficies pleurales y pericardio sin alteraciones. Corazón de tamaño normal. Grandes vasos mediastínicos de trayecto y calibre normales. No se observan linfonodos mediastínicos aumentados de tamaño. Esqueleto torácico sin lesiones traumáticas ni infiltrativas evidentes. Reservorio de quimioterapia en región pectoral derecha, con extremo distal en vena cava superior.

Impresión:
Nódulo pulmonar derecho de naturaleza indeterminada.